TC DE TÓRAX
ANTECEDENTES: CA de colon etapa 4. Control. Se cuenta con tomografía previa para comparar.
HALLAZGOS: Tráquea y bronquios permeables. Parénquima pulmonar sin focos de condensación. No se observan nódulos sospechosos. Pequeñas opacidades nodulares descrita previamente sin variaciones, no mayores de 3 mm. Superficies pleurales normales, sin derrame. Corazón y grandes vasos sin variaciones. No se observan linfonodos hiliares o mediastínicos aumentados de tamaño. No se observan lesiones óseas.
IMPRESIÓN DIAGNÓSTICA: Examen sin hallazgos sugerentes diseminación secundaria del tórax y sin cambios al comparar con estudios previos.